Tomografía computada de tórax

Descripción de hallazgos:
Árbol traqueo-bronquial principal permeable. Escasas secreciones traqueales. Enfisema paraseptal sustancial y moderado enfisema centrolobulillar, de predominio en lóbulos superiores, asociado a algunas bulas, la mayor de ellas 70 mm en su eje máximo en el ápice pulmonar derecho. No se observa imágenes de condensación ni nódulos sospechosos. Superficies pleurales y pericardio sin alteraciones. Corazón de tamaño normal. Calcificación de arterias coronarias. Grandes vasos mediastínicos de calibre y trayecto conservado. Algunas calcificaciones parietales del arco aórtico. Linfonodos agrupados paratraqueales bajos izquierdos y paraaórticos derechos de hasta 8 mm. Adenopatías retrocrurales de hasta 8 mm. Esófago dilatado con contenido hidroaéreo y pequeña hernia hiatal por deslizamiento. Sin lesiones óseas de carácter agresivo.

Impresión:
Enfisema pulmonar. Pequeñas adenopatías retrocrurales. Pequeña hernia hiatal por deslizamiento. Ateromatosis aortocoronaria.